Hallazgos: Árbol traqueo-bronquial principal permeable. Pulmones adecuadamente insuflados. Nódulo de 4 mm en lóbulo inferior izquierdo (imagen 226). Superficies pleurales y pericardio sin alteraciones. Corazón de tamaño normal. Grandes vasos mediastínicos de trayecto y calibre normales. No se observan linfonodos mediastínicos aumentados de tamaño. Esqueleto torácico sin lesiones traumáticas ni infiltrativas evidentes.
Impresión: Pequeño nódulo pulmonar indeterminado, se sugiere controlar.